TC de tórax

Descripción de hallazgos:
Tráquea y bronquios permeables. Pulmones hipoinsuflados. Derrame pleural izquierdo. Atelectasia basal bilateral mayor a izquierda. Grandes vasos del mediastino de trayecto y calibre conservado. Corazón de tamaño normal. Linfonodos hiliares y mediastínicos sin alteraciones. Vía venosa con extremo insinuado en vena cava superior.

Impresión diagnóstica:
Leve derrame pleural izquierdo. Atelectasias basales mayor a izquierda.